Informe de TC de tórax
Hallazgos: Arbol tráqueo bronquial principal de calibre y trayecto conservado. Grandes vasos de trayecto conservado, tronco de la arteria pulmonar presenta un leve aumento de su diámetro que alcanza 31 mm. Pulmones moderadamente insuflados. Se observan múltiples bandas atelectásicas subsegmentarias de predominio en los lóbulos inferiores asociado a algunas áreas parcheadas de vidrio esmerilado. Nódulo calcificado de 6 mm. en segmento apical del lóbulo inferior derecho. Derrame pleural leve a izquierda, laminar a derecha. Corazón levemente aumentado de tamaño en forma global. Leve derrame pericárdico. No se observan adenopatías mediastínicas mayores a 10 mm. Múltiples calcificaciones en ambas mamas.
Impresión: Bandas atelectásicas bilaterales de predominio basal. Leve derrame pleural a izquierda. Cardiomegalia global leve. Leve derrame pericárdico. Aumento del calibre del tronco de la arteria pulmonar. Calcificaciones mamarias bilaterales, se sugiere evaluar en forma dirigida.